TC de tórax

Hallazgos:
Traquea y vía aérea central permeables. Pulmones de volumen normal. Foco de condensación con broncograma aéreo en segmento medial del lóbulo medio, con bronquiolitis adyacente. Focos de vidrio esmerilado peribronquiales en lóbulo superior derecho y lóbulo inferior izquierdo. Gruesa banda atelectásica basal derecha. En mediastino no observo adenopatías. Corazón y vasos de calibre y trayecto normal. No hay derrame pleural ni pericárdico. Estructura ósea sin alteraciones significativas. Hay una bula subpleural en el vértice pulmonar derecho, de 2 cm.

Impresión:
Foco de consolidación y bronquiolitis adyacente en lóbulo medio. Los focos en vidrio esmerilado múltiples bilaterales probablemente también de etiología inflamatoria - infecciosa. Cicatriz parenquimatosa en lóbulo inferior derecho.